Informe de TC de tórax

Descripción de hallazgos:
Arbol traqueobronquial principal permeable. En el parénquima pulmonar se corrobora compromiso difuso, caracterizado por extensa panalización que compromete gran parte de ambos lóbulos inferiores, y las zonas corticales de los restantes lóbulos, no se observa densidades centrolobulillares ni áreas de condensación. No observo derrame pleural. En mediastino hay múltiples adenopatías paratraqueales inferiores aortopulmonares y en la región subcarinal. La arteria pulmonar es de calibre normal, finas calcificaciones en la aorta y arterias coronarias y troncos supraaórticos. La arteria pulmonar tiene un calibre de 3,0 cm. No hay alteraciones pericárdicas. Corazón de tamaño normal.

Impresión diagnóstica:
Enfermedad pulmonar difusa con abundante fibrosis, patrón compatible con UIP. Adenopatías mediastínicas en este mismo contexto. Ateromatosis aorto-coronaria. Signos de hipertensión pulmonar.